Tomografía computada de tórax

Hallazgos:
Árbol tráqueo-bronquial principal permeable. Grandes vasos mediastínicos de trayecto y calibre normal. Pulmones bien insuflados, sin imágenes de condensación. Algunos nódulos calcificados, el mayor de 6 mm, de aspecto benigno. Atelectasias basales subsegmentarias No se observa derrame pleural. No se observa linfonodos mediastínicos aumentados de tamaño. Corazón de tamaño normal. Hernia hiatal. Nódulos tiroideos.

Impresión:
Sin evidencia de compromiso torácico de su enfermedad de base. Hernia hiatal.